TC DE TÓRAX
HALLAZGOS: Árbol traqueo-bronquial principal permeable. Disminución de calibre del bronquio lobar del lóbulo medio, sin cambios. No se observan imágenes de condensación, ni nódulos pulmonares sospechosos. Atelectasia parcial del lóbulo medio, sin cambios. Superficie pleural y pericardio sin alteraciones. Corazón de tamaño normal. Grande vasos mediastínicos de trayecto y calibre normal. El tronco de la arteria pulmonar mide 20 mm. Ateromatosis aórtica leve. Linfonodos subcarinal de 11 mm de diámetro menor, estable. Engrosamiento de tejido nodal en torno a bronquio derecho, que alcanza espesor de 8 mm, sin cambios respecto a estudio previo. Compromiso esquelético difuso de tipo escleróticos en esqueleto axial y apendicular visible, sin variación con respecto al estudio previo.
IMPRESIÓN DIAGNÓSTICA: Compromiso difuso secundario en esqueleto axial y apendicular. Adenopatía subcarinal, engrosamiento peribronquial derecho y atelectasia parcial del lóbulo medio, estables.